TOMOGRAFÍA COMPUTADA DE TÓRAX
HALLAZGOS: Árbol traqueo bronquial principal permeable. No se observan focos de condensación. Signos de enfermedad intersticial fibrosa caracterizada por patrón reticular intralobulillar bilateral de distribución subpleural, con gradiente cráneo caudal asociado a bronquiectasias y bronquioloectasias por tracción y extensa panalización de predominio basal. Este compromiso ha aumentado moderadamente al comparar con estudio previo. Algunas de las imágenes quísticas visualizadas pueden representar enfisema. Granulomas calcificados y pequeño nódulo apical derecho sin cambios. No se observa derrame pleural. Corazón de tamaño normal. Pericardio sin alteraciones. Ateromatosis cálcica de arterias coronarias. El tronco de la arteria pulmonar esta discretamente aumentado de calibre, mide 31 mm. El resto de los grandes vasos mediastínicos es de trayecto y calibre normales. Calcificaciones parietales de aorta y troncos supraaórticos. Linfonodos mediastínicos aumentados de tamaño a nivel de los grupos paraaórticos, paratraqueales inferiores izquierdos, subcarinales, y periesofágicos. El mayor mide 11 mm a nivel del grupo paraaórtico. Esqueleto torácico sin lesiones de aspecto agresivo.
IMPRESIÓN: Enfermedad pulmonar intersticial difusa con patrón de UIP que ha progresado al comparar con estudio previo. Nódulos pulmonares de aspecto benigno. Ateromatosis aortocoronaria.